INFORME DE TC DE TÓRAX

HALLAZGOS:
Árbol traqueo-bronquial principal permeable. Leve derrame pleural izquierdo asociado a atelectasia pasiva. No se observa derrame pleural derecho. No se identificaba focos de condensación. Nódulo sólido poligonal de 5 mm en el segmento anterior del lóbulo superior izquierdo (imagen 159/299). No se identifican nódulos de aspecto sospechoso. No hay signos de neumotórax. Corazón de tamaño normal. No se observa engrosamiento ni derrame pericárdico. Grandes vasos mediastínicos de trayecto y calibre conservados. No se identifican adenopatías hiliares ni mediastínicas. Porciones visibles del esqueleto sin lesiones óseas traumáticas ni destructivas.

IMPRESIÓN:
Leve derrame pleural izquierdo asociado a atelectasia pasiva. Nódulo de aspecto benigno del lóbulo superior izquierdo.